Informe de TC de tórax

Descripción de hallazgos:
Pulmones hipoinsuflados. Traquea y bronquios principales permeables. En el segmento basal anteromedial del lóbulo inferior izquierdo se aprecia un nódulo sólido de 3 mm. No se identifica condensación pulmonar. Corazón de tamaño normal. Pericardio sin alteraciones. Algunas placas de ateroma calcificadas en aorta torácica y arterias coronarias. Grandes vasos mediastínicos de calibre normal. El tronco de la arteria pulmonar mide 25 mm. Granulomas calcificados esplénicos. Aplastamiento parcial de cuerpo vertebral dorsal de T11 Varices esofágicas

Impresión:
Nódulo sólido en el lóbulo inferior izquierdo, inespecífico. Ateroesclerosis aortocoronaria.